Informe de TC de tórax

Descripción de hallazgos:
Examen con artefacto de movimiento, presenta buena opacificación de la arteria pulmonar y sus ramas. No se observa defectos de llene en el árbol arterial pulmonar compatibles con trombos. Tronco de la arteria pulmonar de 21 mm de diámetro. Cámaras cardiacas de tamaño conservado. Grandes vasos mediastínicos sin alteraciones. Escasas placas ateromatosas de vasos supraaórticos. No se observan linfonodos mediastínicos aumentados de tamaño. No se observa derrame pleural ni pericárdico. Placa pleural calcificada pequeña en el segmento basal lateral del lóbulo inferior derecho. Árbol traqueo-bronquial principal permeable, con secreciones en la tráquea. Pulmones adecuadamente insuflados, sin imágenes de condensación ni nódulos sospechosos. Áreas de vidrio esmerilado en zonas declives probablemente por fenómenos hipoventilatorios. Moderado enfisema pulmonar centrolobulillar y paraseptal de predominio en lóbulos superiores. Cambios degenerativos dorsales multisegmentarios, con prominentes osteofitos. Deformidad y acentuados cambios degenerativos glenohumerales izquierdos. Nódulo tiroideo izquierdo de 24 mm.

Impresión:
Examen sin evidencias de tromboembolismo pulmonar. Moderado enfisema pulmonar. Nódulo tiroideo izquierdo.